TOMOGRAFÍA COMPUTADA DE TÓRAX

Antecedente clínico. Enfermedad renal crónica terminal en hemodiálisis. Obs trombosis del tronco braquiocefálico. Neoplasia papilar de tiroides operada. Elevado. Vena yugular interna derecha permeable, sin signos de trombosis. Vena cava superior y tronco venoso braquiocefálico derecho de calibre conservado, sin evidencia de trombosis. Signos de trombosis venosa crónica de vena subclavia derecha y tronco braquiocefálico izquierdo. Circulación colateral a través del mediastino y pared torácica con drenaje principalmente hacia la vena mamaria interna y sistema ácigos. Vena yugular interna izquierda permeable con leve disminución del calibre. Vena subclavia izquierda también permeable y de calibre conservado. No se observan trombos en su interior. Aumento de calibre de la vena intercostal superior izquierda. Aumento de tamaño del VI. No se observan trombos intracavitarios. Leve derrame pericárdico. Aorta torácica de trayecto y calibre normal. El tronco de la arteria pulmonar mide 26 mm. En la región paratraqueal derecha persiste una masa homogénea de contorno bien definido que ha aumentado levemente de tamaño, medía 5,3 x 4.5, cm y mide 5,5 x 4,7 cm. No se observan linfonodos mediastínicos aumentados de tamaño. Signos de tiroidectomía. Tráquea y bronquios permeables. Leve desviación a izquierda y disminución de calibre en el diámetro transversal secundario a la masa previamente descrita. No se observan focos de condensación ni nódulos sospechosos. Bandas parenquimatosas basales izquierdas, de aspecto residual. No se observa derrame pleural. Signos de osteodistrofia renal.

IMPRESIÓN:
Trombosis venosa crónica del tronco venoso braquiocefálico izquierdo y vena subclavia derecha. Leve disminución del calibre de vena yugular interna izquierda. Circulación colateral en la pared torácica y el mediastino. Cardiomegalia. Leve derrame pericárdico. Masa del mediastino paratraqueal derecha de leve mayor tamaño que en estudio anterior.